TC DE TÓRAX

HALLAZGOS:
Tráquea y bronquios principales permeables. No se observan imágenes de condensación ni nódulos pulmonares sospechosos mayores de 3 mm. Superficie pleural y pericardio sin alteraciones. Corazón de tamaño normal. Calcificación en arterias coronarias y stent en el territorio circunflejo. Tronco de la arteria pulmonar de calibre normal. Aorta torácica de calibre y trayecto normales. Como variante anatómica la arteria carótida común izquierda nace del tronco braquiocefálico. No se identifican adenopatías mediastínicas ni hiliares. No se identifican lesiones óseas destructivas evidentes en el esqueleto torácico. Cambios degenerativos de la columna dorsal.

IMPRESIÓN:
Control Ca de colon, sin evidencias de diseminación al tórax. Ateromatosis en arterias coronarias..